TC de tórax
Hallazgos: Tráquea y bronquios de calibre normal, permeables. No se identifican áreas de condensación ni lesiones nodulares pulmonares. Banda lineal parenquimatosa atelectásica en el lóbulo inferior derecho. Superficies pleurales sin engrosamientos o derrame. Corazón de tamaño normal. Aumento de calibre de la arteria pulmonar mide 34 mm. Aorta de calibre y trayecto normales. Vena cava superior y troncos vasculares supraaórticos de calibres conservados. No se identifican adenopatías mediastínicas ni axilares. No se identifican lesiones óseas.
Impresión: Atelectasia subsegmentaria en el lóbulo inferior derecho. Aumento de calibre de la arteria pulmonar